Tomografía computada de tórax
Antecedentes: Neoplasia anal.
Hallazgos: Vía aérea permeable. No se observan focos de condensación o nódulos sospechosos. Numerosas micronódulos calcificados de predominio en las bases pulmonares compatibles con osificación pulmonar idiopática. Nódulos centrolobulillares en el lóbulo superior derecho, mal delimitados, que corresponde a impactación mucosa o leve bronquiolitis. No se observa derrame pleural. Aorta de trayecto y calibre conservado. Arteria pulmonar de calibre normal. Placas de calcio en la pared aórtica y en arterias coronarias. Vía venosa en vena cava superior. Corazón normal. Esófago de grosor conservado. Estructura ósea sin lesiones.
Impresión: Examen sin evidencia de diseminación en el tórax. Nódulos centrolobulillares agrupados en el lóbulo superior derecho que corresponde a impactación mucosa o bronquiolitis infecciosa. Osificación pulmonar dendriforme.